Tomografía computada de tórax
Hallazgos: Àrbol tráqueo bronquial principal permeable. No se observa imágenes de condensación. Los nódulos pulmonares bilaterales, conocidos, persisten de similar forma y tamaño, sin cambios. No han aparecido nuevos nódulos de carácter sospechoso. Leve enfisema paraseptal de predominio en el lóbulo medio y superior derecho, rodeado de escaso vidrio esmerilado, sin cambios respecto de estudio previo. Superficies pleurales y pericardio sin alteraciones. Corazón de tamaño normal. Grandes vasos mediastínicos permeables, de trayecto y calibre normales. Tronco de la arteria pulmonar de 29 mm de diámetro. No se observa linfonodos mediastínicos de tamaño aumentado. Linfonodo paracardíaco prominente, mide 8 mm Esqueleto torácico sin lesiones destructivas evidentes.
Impresión diagnóstica: Nódulos pulmonares, sin cambios. Leve enfisema, estable respecto de estudios previos.